INFORME DE TC DE TÓRAX

DESCRIPCIÓN DE HALLAZGOS:
Árbol traqueo bronquial principal permeable. Grandes vasos mediastínicos sin alteraciones. No se observan linfonodos mediastínicos aumentados de tamaño. Cámaras cardíacas de tamaño normal. No se observa derrame pericárdico ni derrame pleural. Todos los pequeños nódulos pulmonares visibles en TAC previo no han variado de tamaño. No han aparecido nuevos nódulos pulmonares.

IMPRESIÓN:
Pequeños nódulos pulmonares bilaterales sin cambios de tamaño con respecto a tomografía computada previa.